Informe de TC de tórax
Hallazgos: Árbol traqueo-bronquial principal permeable. Tubo traqueal a 1.5 cm de la carina aproximadamente. Ha disminuido el neumotórax en forma bilateral en comparación a estudio previo, observándose re-expansión del pulmón derecho principalmente. El neumotórax izquierdo se encuentra tabicado. Se han retirado los tubos pleurales izquierdos. Se ha instalado un segundo tubo pleural derecho, que tiene su segmento distal en el segmento apical del hemitórax derecho. Persiste un segundo tubo de drenaje pleural en el espacio basal pleural derecho. Derrame pleural laminar derecho. Extensos focos de consolidación en todos los segmentos pulmonares visibles, con broncograma aéreo y algunas zonas de vidrio esmerilado, el de mayor extensión en el LSD. Sonda enteral con extremo distal en estómago. Suturas esternales en porción distal del esternón. Reservorio subcutáneo en pared torácica superior derecha con extremo distal en aurícula derecha y vía venosa izquierda con extremo distal en la vena cava superior. Estructuras mediastínicas desplazadas hacia la izquierda. No se observan adenopatías mediastínicas. Resto sin cambios significativos.
Impresión: Hallazgos compatibles con neumonía multifocal. Neumotórax bilateral, de menor cuantía a derecha y loculado a izquierda. Derrame pleural laminar derecho. Tubo traqueal en posición baja.